Hallazgos: Tubo traqueal insinuado en bronquio fuente derecho. Tráquea y bronquios principales permeables, con oclusión de algunas ramas bronquiales para los segmentos basales de los lóbulos inferiores. Ha aparecido una colección hidroaérea intrapulmonar basal derecha con densidad hemática, que mide aproximadamente 44 x 58 x 70 mm, la cual presenta hacia su aspecto medial y anterior un pequeño foco sugerente de sangrado activo (visible en estudios seriados de Angiotac de abdomen y pelvis). Se asocia la presencia de leve neumomediastino periesofágico y contenido hemático en la región subcarinal adyacente a la pared anterior del esófago y del bronquio fuente derecho. Atelectasia lobar de ambos lóbulos inferiores, con algunas áreas parenquimatosas heterogéneas de menor realce. Atelectasias parciales de la língula y del lóbulo superior izquierdo Moderado derrame pleural bilateral, de mayor cuantía. No se identifica derrame pericárdico. Corazón de tamaño normal. Grandes vasos mediastínicos de trayecto calibre conservados. Como variante anatómica la arteria vertebral izquierda se origina del arco aórtico. No se observa linfonodos mediastínicos aumentado de tamaño. Esófago con contenido líquido, de aspecto hipotónico y tenue realce parietal, posiblemente isquémico. Secuelas de fracturas de plataformas articulares del cuerpo vertebral de T11 y T12. Catéter de hemodiálisis yugular derecho y catéter venoso central derecho con extremo distal en vena cava superior. Leve enfisema las partes blandas de la pared del tórax.
Impresión diagnóstica: Hematoma intrapulmonar basal derecho, con signos sugerentes de sangrado activo. Considerar perforación de vía aérea o esofágica, cercano a la región carinal, correlacionar con antecedentes clínicos. Leve hemo- neumomediastino. Tubo traqueal insinuado en bronquio fuente derecho. Atelectasias de ambos lóbulos inferiores, con algunas áreas intraparenquimatosos de menor realce, que pueden traducir fenómenos de hipoperfusión o necrosis inicial. Derrame pleural bilateral moderado, de mayor cuantía. Se comunican hallazgos a medico tratante.